TC DE TÓRAX

DESCRIPCIÓN DE HALLAZGOS:
Árbol tráqueo-bronquial principal permeable. Pulmones bien insuflados, sin imágenes de condensación. Nódulo mal delimitado en segmento apicoposterior del LSI, de 8 mm, no visible en examen previo. Restantes nódulos pulmonares inferiores a 5 mm., sin cambios respecto a estudio previo. No se observa derrame pleural. No se observa linfonodos mediastínicos aumentados de tamaño. Grandes vasos mediastínicos de trayecto y calibre normal. Corazón de tamaño normal.

IMPRESIÓN DIAGNÓSTICA:
Nódulo en segmento apicoposterior del LSI, de reciente aparición. Restantes nódulos pulmonares estables.